Descripción de hallazgos: Tráquea y bronquios principales permeables. Existe engrosamiento difuso de las paredes bronquiales, áreas de bronquio estenosis, impactación mucosa en bronquios de nivel segmentario en ambos cambios pulmonares, lo que es más marcado en los lóbulos inferiores. Atelectasias subsegmentarias en ambos lóbulos inferiores y lóbulo superior derecho. Focos aislados de quistes subpleurales agrupados en segmento posterior del lóbulo inferior derecho y anterior de ese mismo lóbulo, sin configurar un patrón de enfermedad pulmonar difusa propiamente tal. Aorta torácica de calibre normal con calcificación del arco. Arteria pulmonar de calibre normal. Numerosos linfonodos mediastínicos pero de diámetro inferior a los 10 mm. Corazón de tamaño normal. Derrame pericárdico laminar de distribución anterior. En cortes abdominales se ve un nódulo supra renal derecho, que tiene una densidad espontánea heterogénea, con áreas de densidad de tejido adiposo. También se observa adelgazamientos focales renales.
Impresión: Lesión sugerente de una adenoma supra renal derecho. Cicatrices renales corticales renales sugerentes de pielonefritis crónica. Ateromatosis aórtica. Alteración difusa de la vía asociada a signos de atrapamiento aéreo.